Hallazgos:
Examen técnicamente adecuado con buena opacificación del tronco pulmonar y sus ramas. No se observan defectos de llene intraluminales de las arterias pulmonares y sus ramas bronquiales. El tronco arteria pulmonar de calibre normal. No se observa dilatación de cavidades derechas. Corazón de tamaño normal. Grandes vasos mediastínicos de trayecto calibre normales. Calcificaciones aórticas parietales. Reservorio pectoral izquierdo con catéter subclavio con extremo distal en vena innominada. No se observan linfonodos mediastínicos ni hiliares aumentados de tamaño. Pleura y pericardio sin alteraciones. Tráquea y bronquios principales permeables. Mínimo engrosamiento pleural bilateral.. No hay focos de condensación pulmonar. No se observan nódulos pulmonares sospechosos. Pequeño nódulo pulmonar del segmento basal lateral del lóbulo inferior derecho (imagen 227) presente estudios previos, benigno. Tenues opacidades centrolobulillares en vidrio esmerilado en lóbulos inferiores. Opacidades de aspecto hipoventilatorio subpleurales bilaterales. No se observan lesiones óseas traumáticas ni expectoración.

Impresión diagnóstica:
Examen sin evidencia de tromboembolismo pulmonar. Alguna opacidades centrolobulillares en vidrioesmerilado, inespecifico. Ateromatosis aórtica.